ANTECEDENTES CLÍNICOS: Observación de estenosis venosa central. Enfermedad renal crónica en hemodiálisis. Se asocia estudio para evaluar capital venoso.
DESCRIPCIÓN DE HALLAZGOS: Vía aérea central permeable. Pulmones hipoinsuflados y con artefacto de movimiento, que limita su interpretación. Atenuación difusa no homogénea en vidrio esmerilado del parénquima pulmonar, que puede estar determinado por hipoventilación. Vía aérea central permeable. No se identifican focos de condensación ni nódulos sospechosos. Corazón de tamaño normal. Calcificaciones en vasos coronarios. Pericardio fino, sin derrame. No se observa derrame pleural. Mediante este estudio sólo se obtiene opacificación parcial de los vasos del mediastino, en este contexto, las venas yugular izquierda, ambas subclavias, vena innominada y vena cava superior impresionan de calibre conservado. Menor calibre de la vena yugular derecha, que puede estar en contexto de trombosis parcial crónica. Desarrollo de circulación colateral venosa en la región cervical inferior y pared torácica anterior a derecha, algunas dependientes de la mamaria interna derecha. Vía venosa yugular izquierda, con extremo distal insinuado en vena cava superior. No se observa derrame pleural ni pericárdico significativo. Adenopatías paratraqueales superiores e inferiores derechas, paraaórticas, subaórticas e hiliares bilaterales de hasta 16 mm. Adenopatías axilares izquierdas de hasta 16 mm. Cambios de aspecto edematoso del celular subcutáneo de la pared anterior del tórax. Aorta torácica de calibre normal, con tenues calcificaciones en el arco. Arteria pulmonar de 32 mm de diámetro. Esqueleto torácico sin lesiones agresivas evidentes.
IMPRESIÓN: Imagen dudosa de trombosis parcial crónica de la vena yugular derecha. Ateromatosis coronaria y aórtica. Leve dilatación de la arteria pulmonar. Adenopatías mediastínicas y axilares izquierdas, indeterminadas.